TC de tórax
Descripción de hallazgos: Árbol traqueo-bronquial principal permeable. Pulmones adecuadamente insuflados, sin imágenes de condensación. Finas densidades lineales subpleurales en lóbulo inferior izquierdo que disminuyen parcialmente en decúbito, de carácter inespecífico. Nódulo subsólido de 5 mm en el segmento superior del LII (imagen 90). Nódulo sólido subpleural de 5 mm en segmento basal posterior del lóbulo inferior izquierdo (imagen 242). Superficies pleurales sin alteraciones. Corazón de tamaño normal, sin derrame pericárdico. Grandes vasos mediastínicos de trayecto y calibre normales. No se observan linfonodos mediastínicos ni axilares aumentados de tamaño. Esqueleto torácico sin lesiones infiltrativas ni traumáticas.
Impresión: Pequeños nódulos pulmonares izquierdos sólido y subsólido, indeterminados.